Descripción de hallazgos: Vía aérea principal permeable. Tubo traqueal con extremo a 57 mm. de la carina. Focos de condensación y atelectasia parcial de los lóbulos inferiores. Persisten los múltiples focos de relleno alveolar bilaterales de distribución en parche, de similar distribución que en estudio previo pero que, sin embargo han disminuido de tamaño y densidad. También han disminuido los signos de edema intersticial pulmonar previamente descritos. No se observa neumotórax. Derrame pleural bilateral moderado, mayor a derecha, de mayor cuantía que en examen previo. Grandes vasos del mediastino y corazón sin cambios. Se ha agregado leve derrame pericárdico. También persiste sin variaciones la alteración difusa de la densidad del esqueleto torácico. Catéter central derecho con extremo en tronco venoso braquiocefálico derecho. Sonda enteral avanzada a abdomen.
Impresión: Hallazgos compatibles con neumonia multifocal, con focos de relleno alveolar de menor tamaño y densidad que en examen previo. Derrame pleural bilateral moderado mayor a derecha, de mayor cuantía. Leve derrame pericárdico. Resto sin variaciones significativas.